Tomografía computada de tórax
Descripción de hallazgos: Árbol traqueo-bronquial principal permeable. No se observan imágenes de condensación. Pequeños nódulos pulmonares bilaterales, menores a 3 mm, sin cambios respecto a examen previo. No se observa derrame pleural. Corazón de tamaño normal. Grandes vasos mediastínicos de calibre conservado. El tronco de la arteria pulmonar mide 26 mm, la aorta ascendente 29 mm y la aorta descendente 26 mm. Linfonodos mediastínicos de tamaño conservado. Algunos linfonodos con calcificaciones. Esqueleto torácico sin lesiones óseas destructivas.
Impresión: Pequeños nódulos pulmonares de naturaleza indeterminada, sin cambios respecto a examen previo.